Tomografía computada de tórax

Descripción de hallazgos:
Examen técnicamente adecuado, con buena opacificación de la arteria pulmonar y sus ramas. No se observa defectos de llene en el árbol arterial pulmonar compatibles con trombos. Tronco de la arteria pulmonar de calibre normal, mide 28 mm de diámetro. Cámaras cardiacas de tamaño conservado, con relación VD/VI < 1. Calcificaciones coronarias. Restantes vasos mediastínicos sin alteraciones. Extensa ateromatosis calcificada de la aorta ascendente, arco aórtico, ramas supra-aórticas, aorta descendente y abdominal, con placas de superficie vulnerable en la aorta descendente y en el arco. No se observa linfonodos mediastínicos aumentados de tamaño. Superficies pleurales y pericardio sin alteraciones. Árbol traqueo-bronquial principal permeable, con secreciones en la tráquea y el bronquio principal derecho. Bandas atelectásicas bibasales. Leve enfisema centrolobulillar. Nódulo sólido de 10 mm de diámetro en el segmento posterior del LSD (imagen 132), sin cambios. Aplastamiento del cuerpo vertebral L1, sin cambios y disminución de altura de cuerpos vertebrales dorsales inferiores. Secuela de fractura del tercer arco costal anterior izquierdo. Nódulo tiroideo ístmico de 10 mm, sin cambios. Sonda enteral con extremo distal en el fondo gástrico. Vía biliar extrahepática dilatada, mide 10 mm. Quiste renal izquierdo.

Impresión diagnóstica:
Examen sin evidencias de tromboembolismo pulmonar. Nódulo sólido en el lóbulo superior derecho, sin cambios. Leve enfisema pulmonar. Ateromatosis aórtica y coronaria. Resto del estudio sin cambios.